Informe de TC de tórax
Hallazgos: Tráquea y bronquios permeables, de calibre conservado. Parénquima pulmonar de estructura normal, sin focos de condensación. Pequeño granuloma calcificado en el lóbulo superior izquierdo. Superficies pleurales normales, sin derrame. Placas pleurales bilaterales de contorno liso. Grandes vasos de trayecto y calibre conservado. Corazón de tamaño normal. Pericardio sin alteraciones. Linfonodos hiliares y mediastínicos de tamaño normal. No se identifican lesiones óseas.
Impresión: Examen sin hallazgos sugerentes de diseminación secundaria en el tórax. Placas pleurales bilaterales que pudieran estar en relación con exposición a asbesto.